TC de tórax

Hallazgos:
Tráquea y bronquios principales permeables. No se observa focos de condensación en parénquima pulmonar. Masa mediastínica anterior, bien delimitada de 15.6 x 9.0 x 13.5 cm de diámetro, con extensión superior a la región cervical baja, sin contacto con la glandula tiroidea. Provoca importante desplazamiento de los grandes vasos mediastínicos y compresión de la vena cava superior. Presenta algunas calcificaciones en su espesor y escaso realce tras la administración de medio de contraste, con algunas áreas hipodensas que pueden representar necrosis. Corazón de tamaño normal. Moderado derrame pericárdico. No se identifica linfonodos mediastínicos mayores de 10 mm de diámetro. Aplastamiento y destrucción del cuerpo vertebral L1.

Impresión diagnóstica:
Masa del mediastino anterior con probable invasión pericárdica. Aplastamiento y destrucción del cuerpo vertebral L1.